TC de tórax
Hallazgos: Examen técnicamente adecuado, con buena opacificación de la arteria pulmonar y sus ramas. No se observan defectos de llene en el árbol arterial pulmonar compatibles con trombos. Tronco de la arteria pulmonar de 28 mm de diámetro. Cámaras cardiacas de tamaño conservado, con relación VD/VI < 1. No se observa derrame pericárdico. Calcificaciones coronarias. Extensa ateromatosis parcialmente calcificada de vasos supraaórticos, aorta ascendente, descendente ,abdominal y sus ramas viscerales, con múltiples placas irregulares de aspecto vulnerable en aorta ascendente, previo a la emergencia de los vasos supraaórticos y con mayor compromiso de la aorta torácica descendente y abdominal, con al menos tres regiones en que determinan estenosis de un 40% y una en el tercio medio torácico de aspecto ulcerado. Dilatación de la aorta abdominal infrarrenal, de hasta 40 mm anteroposterior, con tres imágenes de salientes de perfil saculares de 19, 15 y 9 mm a este nivel. El resto de los vasos mediastínicos de trayecto y calibre habitual No se observan linfonodos mediastínicos aumentados de tamaño. Algunos linfonodos menores a 10 mm, parcialmente calcificados. Leve derrame pleural derecho. Árbol traqueo-bronquial principal permeable. Dilatación de bronquios en ambas bases pulmonares. Enfisema pulmonar paraseptal sustancial bilateral y centroacinar leve. Tenues opacidades en vidrio esmerilado bilaterales de predominio periférico. Opacidad periférica del lóbulo medio de base pleural, que impresiona desplazar levemente los vasos. Pequeño nódulo pulmonar de 4 mm (imagen 212) en el segmento basal anterior del LID. Atelectasias subsegmentarias bibasales. Leve acuñamiento anterior del cuerpo vertebral de T12. Espondilosis cervical y dorsal multisegmentaria. Pequeña lesión esclerótica del cuerpo esternal, de densidad cercana a 800 UH, sugerente de foco de enostosis. Hernia hiatal, con ascenso del fondo y parte del cuerpo gástrico, con retención parcial del contenido hacia el esófago proximal. Vesícula en porcelana y colecistolitiasis. Cicatrices renales bilaterales. Lesiones hipodensas renales bilaterales y lesión focal hepática hipodensa de 11 mm en el segmento IV b
Impresión diagnóstica: Examen sin evidencias de tromboembolismo pulmonar. Extensa enfermedad ateromatosa de vasos supraaórticos, aorta torácica, abdominal y ramas viscerales, con múltiples placas vulnerables en aorta torácica y descendente, una de ellas de aspecto ulcerado. Dilatación aneurismática de la aorta infrarrenal, con imagen de 3 aneurismas saculares. Enfisema pulmonar. Opacidad periférica del lóbulo medio, que puede corresponder a un foco de condensación inflamatorio - Infeccioso o una atelectasia redonda. Tenues opacidades en vidrio esmerilado bilaterales, sugerentes de neumonía intersticial descamativa, parece menos probable un origen inflamatorio - Infeccioso. Pequeño nódulo del LID, indeterminado. Leve derrame pleural derecho. Vesícula en porcelana y colecistolitiasis. Hernia hiatal, con retención parcial de contenido esofágico. Cicatrices renales bilaterales. Lesiones hipodensas renales bilaterales y hepática, posiblemente quísticas.